TC de tórax

Descripción de hallazgos:
Examen limitado por marcado artefacto de movimiento respiratorio. Vía aérea principal permeable, con engrosamiento difuso las paredes bronquiales y secreciones en la tráquea proximal. Derrame pleural bilateral moderado, sin signos de loculación. Pequeño foco de condensación periférico en el segmento lateral del lóbulo medio. Atelectasia parcial de los lóbulos inferiores. Engrosamiento septal liso pulmonar bilateral y tenue vidrio esmerilado perihiliar. Dilatación del tronco arterial pulmonar, mide 35 mm. Aorta torácica con extensas calcificaciones parietales. Corazón aumentado tamaño, principalmente por dilatación de las aurículas. Calcificaciones coronarias y del anillo mitral. No se observa derrame pericárdico. Sonda enteral avanzada a estómago. Esófago proximal dilatado. Linfonodos mediastínicos de hasta 10 mm, varios calcificados. Acuñamientos vertebrales dorsales y lumbares múltiples.

Impresión diagnóstica:
Derrame pleural bilateral moderado. Foco de condensación periférico en el lóbulo medio. Atelectasias bibasales. Algunos signos de edema pulmonar. Cardiomegalia, por dilatación biauricular. Dilatación de la arteria pulmonar. Ateromatosis aortocoronaria.